INFORME DE TC DE TÓRAX
HALLAZGOS: Con respecto a estudio previo se aprecia tubo de pleurostomía por vía intercostal anterolateral derecha, su extremo distal en aspecto superior y externo de la cavidad pleural derecha, en relación a derrame. Con respecto a estudio previo derrame pleural ha disminuido, y se aprecia muy escasa burbujas de gas en espacio pleural y la pared torácica derecha. Las opacidades pulmonares no han variado significativamente. Vía aérea central permeable, escasas secreciones adosadas al lumen de la tráquea y bronquios. Adenopatías hiliares y mediastínicas sin cambios. Impregnación con contraste de los parénquimas renales. El resto del estudio no ofrece variaciones significativas que consignar.